TC de tórax

Hallazgos:
Disección de aorta abdominal y torácica de curso ascendente, desde el sitio de inserción de la endoprótesis aórtica abdominal hasta la raíz aórtica. Lúmenes falso y verdadero permeables con flujo enlentecido en el lumen falso. Se extiende y diseca los troncos supraaórticos: En la aorta ascendente no se demuestra flujo e impresiona existir trombosis del lúmen falso. - Tronco arterial braquiocefálico disecado en toda su extensión. - Arteria subclavia derecha disecada completamente con extensión a la arteria axilar. - Arteria subclavia izquierda en su origen muestra una disección de 9mm de extensión. Hacia distal se encuentra permeable y originándose del lumen verdadero. - Ambas arterias vertebrales permeables, sin disección. - Ambas carótidas comunes disecadas hasta la porción visible. Arterias coronarias derecha e izquierda permeables, emergen del lumen verdadero. La aorta torácica mantiene un diámetro normal. No se observan extravasaciones del contraste en el tórax. Cámaras cardiacas de tamaño conservado. Discreto derrame pericárdico. Moderado derrame pleural bilateral asociado a atelectasia pasiva de segmentos pulmonares basales. No se observan colecciones hemáticas. Árbol tráqueo bronquial principal permeable. No se identifican focos de condensación ni nódulos de aspecto sospechoso. Tubo traqueal con extremo distal en el origen del bronquio fuente derecho. No se observa linfonodos mediastínicos aumentados de tamaño.

Impresión diagnóstica:
Disección aórtica tipo A de Stanford, desde el sitio de inserción de la endoprótesis aórtica abdominal hasta la raíz aórtica, con extensión a troncos supraaórticos, sin evidente compromiso de arterias coronarias. Moderado derrame pleural bilateral.